TC DE TÓRAX
DESCRIPCIÓN DE HALLAZGOS: Árbol traqueobronquial principal permeable. Leve engrosamiento difuso de las paredes bronquiales, secreciones traqueales y en bronquios fuentes. Ascenso del hemidiafragma derecho, con atelectasias subsegmentarias de ambos lóbulos inferiores, lóbulo medio y língula. Enfisema centrolobulillar y paraseptal moderado. Parénquima pulmonar sin imágenes categóricas de condensación ni nódulos mayores de 5 mm. Pequeño nódulo de 3mm (imagen 101) en lóbulo superior izquierdo, inespecífico. Derrame pleural derecho laminar. Pericardio sin alteraciones. Corazón aumentado de tamaño. Calcificaciones en arterias coronarias. Restantes grandes vasos mediastínicos de calibre conservado. Aorta tortuosa y de calibre en límite alto, mide hasta 40 mm en porción ascendente. Calcificaciones parietales aórticas. Arteria bronquial dilatada con origen en aorta descendente, mide 2,5 mm. Vasos carotídeos de trayecto tortuoso. No se observa linfonodos mediastínicos aumentados de tamaño. Linfonodos calcificados hiliares derechos y prevasculares. Nódulo sólido mamario izquierdo de 13mm . Asocia la presencia de linfonodos axilares izquierdos de morfología redondeada de hasta 10 mm. Fractura del 5to arco costal posterior izquierdo, no desplazada, sin signos de consolidación. Fracturas por aplastamiento de los cuerpos vertebrales de T3, T6 y T7. Fractura de la plataforma superior del cuerpo vertebral de T4.
IMPRESIÓN: Nódulo mamario izquierdo asociado a adenopatías axilares ipsilaterales, de naturaleza indeterminada, considerar estudio dirigido. Ascenso del hemidiafragma derecho y derrame pleural laminar ipsilateral. Atelectasias subsegmentarias bibasales. Fractura costal izquierda de aspecto reciente. Enfisema pulmonar moderado. Ateromatosis aortocoronaria. Fracturas por aplastamiento en cuerpos vertebrales torácicos.